TC de tórax

Antecedentes clínicos: Enfermedad aneurismática difusa. Aorta torácica de calibre y trayecto conservados en todos sus segmentos. La válvula aórtica es tricúspide. Medidas de la aorta. Segmento Medida (mm) Anillo valvular aórtico 29 x 24 Porción sinusal (velos valvulares) 34 x 37 x 40 Unión sino-tubular 34 x 35 Aorta ascendente proximal 35 x 36 Aorta ascendente distal 36 x 35 Arco aórtico transverso 30 x 30 Arco aórtico distal 28 x 28 Istmo 26 x 24 Aorta descendente 22 x 24 Vasos supraaórticos de trayecto y calibre normal Tronco de la arteria pulmonar de 29 mm de diámetro. Dilatación de arteria bronquial derecha hasta 3 mm. Corazón de tamaño normal. Linfonodos mediastínicos de tamaño normal. Superficies pleurales y pericardio sin alteraciones. Árbol traqueo-bronquial principal permeable. Pulmones adecuadamente insuflados, sin imágenes de condensación ni nódulos pulmonares de aspecto sospechoso. No se observa lesiones óseas de aspecto agresivo.

Impresión:
Leve dilatación de arteria bronquial derecha. Resto sin hallazgos significativos.